Informe de TC de tórax

Hallazgos:
Artefacto de movimiento e hipoinsuflación que limita la calidad del estudio. Vía aérea central permeable. Atelectasias subsegmentarias en ambos lóbulos inferiores, lóbulo medio y língula. No se observan focos de condensación ni nódulos sospechosos mayores de 5mm en éstas condiciones. Leve derrame pleural bilateral, mayor a izquierda. Corazón aumentado de tamaño a expensas de dilatación de las cámaras cardíacas izquierdas. No se observa derrame pericárdico. Grandes vasos mediastínicos de trayecto de calibre normales. Placas de ateroma en arco aórtico. No se observa adenopatías mediastínicas ni hiliares ni axilares. No se observa lesiones óseas destructivas. Desviación escoliótica de la columna torácica, aumento de la cifosis dorsal y cambios degenerativos multisegmentarios. En las porciones visibles del abdomen se identifica una masa- engrosamiento neoplásico, dependiente del cuerpo y fondo gástrico, que mide aproximadamente 14,6 x 14 x 13 cm. Asocia múltiples lesiones focales hepáticas hipovasculares de aspecto secundario en ambos lóbulos, la mayor de 7,2 cm. Adenopatías de hasta 20 mm en el hilio hepático, una adyacente a la glándula suprarrenal. Adenopatías en ligamento gastrohepático de hasta 10 mm.

Impresión diagnóstica:
Estudio torácico sin evidencia diseminación torácica del primario conocido. Leve derrame pleural bilateral, mayor a izquierda. Crecimiento de cámaras cardíacas izquierdas. Leve ateromatosis aórtica. Masa gástrica de aspecto neoplásico. Múltiples lesiones focales hepáticas de aspecto secundario, asociadas a adenopatías en el hilio y en ligamento gastrohepático.